TC DE TÓRAX

HALLAZGOS:
Enfermedad pulmonar difusa caracterizada por la presencia de densidades irregulares y reticulares corticales bilaterales, con discreto predominio basal. Estas densidades reticulares se asocian a bronquiectasias por tracción lo que indica fibrosis. No se observa paralización como patrón predominante. No se observan nódulos micronodulos centro lobulillares ni áreas de atenuación en vidrio esmerilado. El árbol traque bronquial principal se observa permeable. En mediastino se observa algunos linfonodos discretamente aumentados de tamaño, no mayores de 11 a 12 mm. de diámetro. La vena pulmonar superior izquierda drena al tronco venoso braquiocefalico izquierdo. Drenaje venoso anómalo del lóbulo superior derecho.

IMPRESIÓN DIAGNÓSTICA:
Enfermedad pulmonar difusa con aumento de fibrosis. Por sus características puede corresponder a una UIPO o NSIP fibrosa. Drenaje venoso anómalo del lóbulo superior izquierdo.